Informe de TC de tórax

Hallazgos:
Árbol tráqueo-bronquial principal permeable. Algunos divertículos traqueales. Grandes vasos mediastínicos de trayecto y calibre normal. Pulmones sin imágenes de condensación ni nódulos sospechosos. Patrón reticular de predominio periférico y en las bases. Bronquiectasias por tracción y extensa panalización. Respecto a estudio previo han aumentado considerablemente estas alteraciones. No se observa derrame pleural. Linfonodo paratraqueal derecho de 12mm de diámetro menor. El resto de los linfonodos mediastínicos todos menores de 10mm. Corazón de tamaño normal. Ateromatosis aórtica y coronaria. Pequeña hernia hiatal por deslizamiento.

Impresión:
Hallazgos compatibles con fibrosis pulmonar patrón UIP con aumento de las alteraciones respecto a examen del 2007.